DESCRIPCIÓN DE HALLAZGOS: Aorta torácica permeable y de calibre normal en todos los segmentos, no se observa flap de disección ni hematoma intramural. Orígenes de arterias coronarias, troncos supraaórticos, arteria mesentérica superior, tronco celíaco y arterias renales permeables. Corazón de tamaño conservado, no se observa derrame pericárdico. No se identifican adenopatías ni derrame pleural. Tronco arterial pulmonar de calibre normal. Vía aérea principal permeable. Trazas de enfisema centroacinar. No se observa focos de condensación ni nódulos de carácter sospechoso. Sin lesiones óseas de carácter agresivo. Pequeño nódulo tiroideo izquierdo hipodenso. Imágenes focales hepáticas y renales hipodensas aspecto quístico. Pequeñas calcificaciones en el seno renal izquierdo.
IMPRESIÓN: Mínimo enfisema pulmonar. Nódulo tiroideo izquierdo.